Informe de TC de tórax

Hallazgos:
Árbol traqueo-bronquial principal permeable. No se identifican focos de condensación. Nódulo sólido de 3 mm apical del lóbulo superior derecho (imagen 64), sin cambios. Nódulos sólidos poligonales de hasta 6 mm de predominio en lóbulos inferiores con características de linfonodos intrapulmonares. Fina banda atelectásica en lóbulo medio. Superficies pleurales y pericardio sin alteraciones. Corazón de tamaño normal. Grandes vasos mediastínicos de calibre y trayecto normal. Arteria vertebral izquierda accesoria. No se identifican adenopatías hiliares o mediastínicos mayores 10 mm. Pequeña hernia de Bochdalek izquierda. Esqueleto torácico sin lesiones de aspecto agresivo.

Impresión:
Pequeño nódulo apical derecho sin cambios.